TOMOGRAFÍA COMPUTADA DE TÓRAX
HALLAZGOS: Árbol tráqueo-bronquial principal permeable. Impactacion mucosa de varios bronquios subsegmentarios en ambos pulmones. Grandes vasos mediastínicos de trayecto y calibre normal. En el segmento anterior del LSI, se observa imagen condensante con halo en vidrio esmerilado y que contacta la pleura en la parte superior. Se identifican numerosos nodulos pulmonares menores de 5 mm de diámetro. Los de mayor tamano son los siguientes Localización Tamaño (mm) tipo Apical LSD 4 Vidrio esmerilado Anterior LSD 4 Vidrio esmerilado Anterior LSD 4 Vidrio esmerilado Posterior LSD 4 Vidrio esmerilado Anteromedial LII 4 Vidrio esmerilado Opacidad en banda en el segmento lingular inferior que puede corresponder a atelectasia subsegmentaria. Engrosamiento pleural a nivel del segmento lateral del LII No se observa derrame pleural. No se observa linfonodos mediastínicos aumentados de tamaño. Corazón de tamaño normal. Múltiples nódulos tiroideos hipodensos con predominio en el lóbulo tiroideo izquierdo. En el cuerpo vertebral D6 se observa pequeño hemangioma. Hígado con múltiples quistes simples y en el segmento 6 se observa imagen quística que puede corresponder a dos quistes simples juntos o un quiste con tabiques. Pectus excavatum
IMPRESIÓN DIAGNÓSTICA: Lesión focal del LSI. En el diagnostico diferencial considerar lesión inflamatoria/infecciosa vs neoplasia. Nodulos pulmonares sólidos y subsólidos de naturaleza indeterminada. Bocio multinodular.